Informe de TC de tórax
Hallazgos: Vía aérea principal permeable. No se observa focos de condensación ni nódulos pulmonares sospechosos. Atelectasias subsegmentarias bibasales, algo mayor a izquierda. Derrame pleural laminar izquierdo. Grandes vasos mediastínicos permeables. El tronco arterial pulmonar mide 40 mm. Corazón de tamaño normal. Prótesis valvular aórtica. Ha disminuido significativamente el derrame pericárdico, el cual es de cuantía leve, presenta una burbuja de gas en el receso lateral. No se identifica colecciones mediastínicas delimitadas, sólo se observa aumento de la densidad y leve cantidad de líquido libre en el mediastino anterior retroesternal. Linfonodos mediastínicos menores de 10 mm. No se observa adenopatías hiliares. Aumento de volumen y densidad de las partes blandas de la pared torácica izquierda del sexto espacio intercostal anterior, mal delimitado, no evidente en examen previo. Alambres de esternotomía continuos y bien alineados. La esternotomía media presenta una distancia máxima de 6 mm entre los segmentos óseos en el tercio medio y superior del cuerpo. No se observa lesiones óseas destructivas.
Impresión diagnóstica: Resolución de la colección mediastínica retroesternal y significativa disminución del derrame pericárdico. Líquido residual en mediastino anterior. Cambios de aspecto inflamatorio de las partes blandas de la pared torácica anterior izquierda. Dilatación de la arteria pulmonar. Derrame pleural laminar izquierdo.